Informe de TC de tórax

Hallazgos:
Se logra adecuado contraste a nivel de arteria pulmonar y ramas segmentarias. Defectos de llene correspondientes a trombos visibles en arterias derechas : segmentarias para el segmento posterior del lóbulo superior , arteria interlobar , arterias para el lóbulo medio e inferior y en pequeñas ramas para segmento basal posterior derechos. A izquierda se visualiza defecto de llene en rama arterial para el segmento basal posterior del lóbulo inferior y para el segmento anterior del lóbulo superior. Arteria pulmonar a nivel de la bifurcación de calibre normal. Cámaras cardiacas de tamaño normal, sin desviación de septo y con relación VD/VI menor a 1. Árbol tráqueo-bronquial principal permeable. Grandes vasos mediastínicos de trayecto y calibre normal. Pulmones bien insuflados, sin imágenes de condensación ni nódulos. No se observa derrame pleural. No se observa linfonodos mediastínicos ni hiliares aumentados de tamaño. En segmento abdominal incorporado en la adquisición se visualiza :Hígado muestra en segmento VIII lesión hipodensa de 17mm compatible con quiste simple.Riñón derecho muestra litiasis de 3mm en grupo caliciario inferior y riñon izquierdo muestra cálculo de 2mm en grupo caliciario superior.

Impresión diagnóstica:
Signos de tromboembolismo pulmonar bilateral, sin signos de sobrecarga derecha. Quiste hepático de aspecto simple. Litiasis renal bilateral.